TC de tórax
Hallazgos: Árbol traqueobronquial principal permeable. Engrosamiento leve de las paredes bronquiales. Parénquima pulmonar sin imágenes de condensación. Nódulo de 3 mm en el lóbulo medio (imagen 137). Opacidad nodular el lóbulo superior izquierdo de 3 mm (imagen 121). Algunos nódulos calcificados pequeños de aspecto benigno. Superficies pleurales y pericardio sin alteraciones. Corazón de tamaño normal. Grandes vasos mediastínicos de trayecto y calibre normales. Como variante anatómica se identifica origen común del tronco braquiocefálico y arteria carótida izquierda. No se observa linfonodos mediastínicos aumentados de tamaño. No se aprecia lesiones óseas traumáticas ni destructivas.
Impresión: Pequeños nódulos pulmonares inespecíficos.